Informe de TC de tórax
Hallazgos: Árbol traqueo-bronquial principal permeable. No se observan imágenes de condensación ni nódulos sospechosos de malignidad. Granuloma calcificado de 2 mm en lóbulo inferior izquierdo. Superficies pleurales y pericardio sin alteraciones. Corazón de tamaño normal. Grandes vasos mediastínicos de calibre y trayecto conservado. No se observan adenopatías mediastínicas. Esqueleto torácico sin lesiones traumáticas ni infiltrativas evidentes.
Impresión diagnóstica: Examen sin hallazgos de significado patológico.